INFORME DE TC DE TÓRAX

DESCRIPCIÓN DE HALLAZGOS:
Tráquea y bronquios de calibre normal, permeables. Nódulos de 3 mm en segmentos del lóbulo superior e inferior derecho y lobulo inferior izquierdo, sin variación de tamaño. Nódulo en vidrio esmerilado de 20 mm. Peribroncovascular en segmento superior del lóbulo inferior izquierdo que mide previamente de 15 mm. Presenta pequeña dilatación bronquial en su espesor (imagen 165). No se han agregado áreas sólidas. Bandas atelectásicas subsegmentarias en lóbulos inferiores y en lóbulo medio. No se ha agregado lesiones nodulares pulmonares ni áreas de condensación. No se ha agregado derrame pleural. Corazón de tamaño normal. Calcificación en anillo valvular mitral. Arteria pulmonar de calibre conservado. Aorta de calibre normal, elongada. Placas de ateroma en las paredes. Troncos vasculares supraaórticos de calibre normales. No se han agregado adenopatías mediastínicas. Nódulo tiroidea izquierdo de 9 mm, de mayor tamaño respecto del control previo que media 5 mm. No se han agregado lesiones óseas destructivas.

IMPRESIÓN:
Control de melanoma invasor. Nódulos pulmonares indeterminados bilaterales, que han permanecido estables. Nódulo en vidrio esmerilado persistente en lóbulo inferior izquierdo, que evidencia incremento de tamaño respecto del control previo, sugiere lesión neoplásica primaria pulmonar de lento crecimiento. Leve incremento de tamaño del nódulo tiroideo izquierdo. Resto sin cambios.